Tomografía computada de tórax
Hallazgos: Artefacto por movimiento, lo que degrada la calidad de la imagen. Árbol traqueobronquial principal permeable. Moderado derrame pleural bilateral, con componente intracisural, sin signos de tabicación, que determinan atelectasia total de LII y parcial del LID. Focos de atenuación en vidrio esmerilado y relleno alevolar de distribución parcheada, de predominio peribroncovascular en lóbulos superiores. Corazón de tamaño normal. Pericardio sin alteraciones. Grandes vasos mediastíncos de calibre y trayecto normales. No se observan linfonodos mediastínicos aumentados de tamaño. Cateter venoso central yugular izquierdo con extremo distal en tronco vena innominada. Sonda enteral con extremo distal infradiafragmático. No se observan lesiones traumáticas ni destructivas en el esqueleto toráxico.
Impresión: Derrame pleural moderado bilateral que determina atelectasias de ambos lóbulos inferiores. Focos de vidrio esmerilado y relleno alveolar bilaterales que pueden estar en el contexto de un proceso inflamatorio-infeccioso.